Tomografía computada de tórax

Hallazgos:
Se ha retirado el tubo endotraqueal. Vía aérea principal permeable, con escasas secreciones en tráquea. Estabilidad de tamaño de la mayoría de los nódulos pulmonares comparables. Algunos nódulos se aprecian de leve menor tamaño y también han disminuido el vidrio esmerilado en halo que marginaban a algunos de ellos. Los nódulos cavitados en su mayoría muestran contenido aéreo y otros, en menor número presentan aún escaso contenido líquido. Prácticamente se ha resuelto la atelectasia parcial de los segmentos basales de los lóbulos inferiores así como el leve derrame pleural bilateral. Grandes vasos mediastínicos sin cambios. Corazón de tamaño normal. No se observa derrame pericárdico. Sonda enteral a través del esófago con extremo distal en estómago. No se observan linfonodos mediastínicos aumentado de tamaño. Catéter venoso central derecho con extremo distal en vena cava superior. Esqueleto torácico sin lesiones.

Impresión:
Estabilidad del compromiso nodular pulmonar bilateral compatible con embolias sépticas, observando disminución de tamaño y de las opacidades en halo en vidrio esmerilado de algunos de ellos. No han aparecido nuevas lesiones. Resolución del derrame bilateral.